Informe de TC de tórax

Hallazgos:
Árbol traqueo-bronquial principal permeable. Pulmones adecuadamente insuflados, sin imágenes de condensación ni nódulos. Superficies pleurales y pericardio sin alteraciones. Protrusión ósea del séptimo arco postal posterior dirigido hacia antero-inferior, con aspecto de un osteocondroma. Corazón de tamaño normal. Grandes vasos mediastínicos de trayecto y calibre normales, arteria pulmonar de diámetro de 21 mm. No se observan linfonodos mediastínicos aumentados de tamaño. Esqueleto torácico sin lesiones.

Impresión diagnóstica:
Protrusión ósea del séptimo arco postal posterior, de aspecto no agresivo compatible con un osteocondroma.